TC de tórax

Descripción de hallazgos:
Vía aérea principal permeable. No se observa focos de condensación. Nódulo pulmonar sólido de 5 mm en segmento basal posterior del lóbulo inferior derecho que, respecto a cortes altos de tomografía computada de abdomen del 2013, no muestra variaciones de tamaño. No se observa derrame pleural. Grandes vasos mediastínicos de calibre conservado. Corazón de tamaño normal. Linfonodos mediastínicos de tamaño normal.

Impresión:
Pequeño nódulo pulmonar basal derecho de naturaleza indeterminada, estable en tamaño.